Tomografía computada de tórax

Hallazgos:
Árbol traqueo-bronquial principal permeable. Pulmones adecuadamente insuflados, sin imágenes de condensación ni nódulos. Se han resuelto la mayoría de las imágenes de relleno alveolar y en vidrio esmerilado presentes en examen previo, actualmente hay pequeños focos, no presentes en examen previo, en los segmentos basal medial derecho y medial del lóbulo medio. Opacidades en banda, asociado a nódulos calcificados de aspecto cicatricial en LSI, sin cambios. Granuloma calcificado en língula sin cambios. Superficies pleurales y pericardio sin alteraciones. Corazón de tamaño normal. Grandes vasos mediastínicos de trayecto y calibre normales. No se observan linfonodos mediastínicos aumentados de tamaño. Esqueleto torácico sin lesiones agresivas.

Impresión diagnóstica:
Control de Ca renal sin evidencias de diseminación intratoráxica de su enfermedad de base. Resolución casi completa de los focos de relleno alveolar y vidrio esmerilado, sugerentes de COP. Resto del examen no presenta cambios significativos para consignar.